Informe de TC de tórax

Descripción de hallazgos:
Examen técnicamente adecuado, con buena opacificación de la arteria pulmonar y sus ramas. No se observan defectos de llene en el árbol arterial pulmonar compatibles con trombos. Tronco de la arteria pulmonar de 29 mm de diámetro. Corazón de tamaño normal, con relación VD/VI < 1. Grandes vasos mediastínicos de calibre y trayecto normales, con placas de ateroma calcificadas en el arco aórtico y en las arterias coronarias. No se observan linfonodos mediastínicos aumentados de tamaño. Superficies pleurales y pericardio sin alteraciones. Árbol traqueo-bronquial principal permeable. No se observa imágenes de condensación ni nódulos de carácter sospechoso. Pequeño nódulo de 5 mm en el segmento basal lateral del lóbulo inferior izquierdo (imagen 188), sin variaciones significativas con respecto a estudio previo. Leve reticulado subpleural en la regiones superiores. Esqueleto torácico sin lesiones traumáticas ni infiltrativas de evidentes. Esófago torácico aumentado de calibre, con contenido líquido - aéreo.

Impresión:
Examen sin evidencias de tromboembolismo pulmonar. Pequeño nódulo pulmonar del lóbulo inferior izquierdo, sin cambios. Dilatación esofágica. Ateromatosis aorto-coronaria.